Hallazgos: Vía aérea permeable y de calibre conservado. En el parénquima los nódulos pulmonares persisten sin variaciones significativas, algunos de ellos menos definidos en sus contornos al comparar con el estudio anterior. Han aparecido escasas opacidades peribronquiales derechas. El derrame pleural derecho ha aumentado levemente. El derrame izquierdo leve, loculado, ocupa principalmente la región inferior con un componente intracisural. Atelectasia pulmonar en relación con el derrame pleural en ambos lados. Se ha resuelto el hemotórax izquierdo. Grandes vasos y corazón sin cambios. Vía venosa en vena cava superior. Pericardio normal. Linfonodos mediastínicos e hiliares normales. Esófago de grosor conservado con sonda enteral. Con el uso de contraste se han hecho evidentes las colecciones en la región paravertebral superior lateralizadas a izquierda, sin cambios de tamaño. Colección intramuscular en el hombro izquierdo de 23 mm de diámetro, parcialmente visible en estudios previos. Estructura ósea sin cambios.
Impresión: Leve derrame pleural izquierdo tabicado. Derrame pleural derecho de leve mayor cuantía. Nódulos pulmonares sin cambios significativos. Colecciones paravertebrales superiores izquierdas de similar tamaño. Colección muscular en el hombro izquierdo.